Descripción de hallazgos:
Árbol traqueo-bronquial principal permeable. Tapones mucosos subsegmentarios. Significativa resolución de las opacidades en vidrio esmerilado descritas previamente, persistiendo algunas tenues residuales asociadas a retículo de predominio periférico en el hemicampo derecho. Foco de condensación nodular descrita en lóbulo superior derecho se observa de menor tamaño, actualmente mide 15 mm (previo 20 mm), con mínimo vidrio esmerilado marginal actual, manteniendo broncograma aéreo. Leve engrosamiento septal liso apical bilateral asociado a vidrio del lado en el aspecto declive de lóbulos superior e inferior izquierdos, de aspecto congestivo. Persisten los pequeños nódulos pulmonares bilaterales sólidos, de similar número y tamaño. Leve enfisema paraseptal estable. Se ha desarrollado moderado derrame pleural izquierdo moderado de la densidad líquida y sin signos de loculación. Determina atelectasia prácticamente completa del lóbulo inferior y lingular. Cardiomegalia de predominio biauricular. Prótesis valvular mitral. Discreto derrame pericárdico. Grandes vasos mediastínicos de trayecto y calibre normales. Calcificaciones parietales aórticas. Menor tamaño de las adenopatías hiliares. Adenopatías subcarinal de 13 mm y subaórtica de 10 mm. Enfisema de las partes blandas de la región infraclavicular y humeral derechas. Esqueleto torácico sin lesiones de aspecto agresivo. Suturas metálicas de esternotomía continuas. Colelitiasis. Aerobilia.

Impresión:
Ha aparecido moderado derrame pleural izquierdo que determina atelectasia casi completa del LII y la língula. Cardiomegalia de predominio biauricular asociada a signos de edema intersticial. Significativa disminución de las opacidades en vidrio esmerilado, y menor tamaño de la condensación nodular del LSD y de las adenopatías hiliares, impresiona por resolución parcial de cuadro inflamatorio-infeccioso. Resto sin cambios significativos que consignar.